Descripción de hallazgos:
Vía aérea principal permeable. Engrosamiento de la pared traqueal en su porción cartilaginosa, con respeto de la pared posterior y zonas irregulares de la superficie del lumen, hallazgos que se extiende hasta los bronquios fuentes. El lumen de la tráquea impresiona de calibre conservado. Pulmones adecuadamente insuflados, sin imágenes de condensación. Nódulo alargado de 8 x 5 mm en segmento lingular inferior (imagen 111), que impresiona ubicado en el lumen de un bronquio subsegmentario. No se observa otros nódulos pulmonares. Superficies pleurales y pericardio sin alteraciones. Corazón de tamaño normal. Grandes vasos mediastínicos de trayecto y calibre normales. No se observa linfonodos mediastínicos aumentados de tamaño. Esqueleto torácico sin lesiones traumáticas ni infiltrativas evidentes.

Impresión:
Nódulo pulmonar izquierdo, que plantea el diagnóstico diferencial entre tapón mucoso versus implante endobronquial. Engrosamiento de la pared traqueobronquial sugerente de traqueobroncopatía osteocondroplastica.